INFORME DE TC DE TÓRAX

HALLAZGOS:
Tráquea y bronquios permeables. Retículo subpleural bilateral de predominio superior, estable. En los lóbulos inferiores, persisten sin cambios significativos los focos de fibrosis peribroncovascular, algo mayor a derecha, asociados a vidrio esmerilado y disminución de volumen, sin panalización. No se han agregado áreas de condensación ni lesiones nodulares pulmonares. Leve enfisema pulmonar paraseptal, sin cambios. No se ha agregado derrame pleural. Corazón de tamaño normal. Arteria pulmonar de calibre conservado. Aorta de calibre y trayecto normales, con pequeñas placas de ateroma en el cayado. Signos de trombosis venosa crónica yugular interna derecha con desarrollo de colaterales venosas en el hemitórax izquierdo. No se han agregado adenopatías en mediastino. Algunos linfonodos hiliares derechos. No se han agregado lesiones óseas.

IMPRESIÓN DIAGNÓSTICA:
Examen sin evidencias de diseminación al tórax. Enfermedad pulmonar intersticial fibrosante bilateral, sin variación. Leve enfisema pulmonar. Trombosis venosa crónica yugular interna derecha.